Informe de TC de tórax
Descripción de hallazgos: Artefacto de movimiento respiratorio. Tráquea y bronquios principales de calibre normal, permeables. Vidrio esmerilado parcheado difuso bilateral. Leve retículo subpleural en ambos lóbulos superiores y en ambas bases pulmonares, asociado a bronquiectasias y bronquiolectasias. Mayor compromiso fibrosante en el aspecto anterior de ambos lóbulos superiores de ambas bases pulmonares. No se identifican áreas de condensación. Linfonodos intrapulmonares bilaterales. No se observa derrame pleural. Leve engrosamiento difuso no calcificado del pericardio. Corazón de tamaño y configuración normales. Calcificaciones en arterias coronarias. Pequeña calcificación en pared ventricular derecha de 2 mm. Arteria pulmonar de calibre normal. Aorta de calibre y trayecto normal, con placas de ateroma calcificadas en las paredes. Tronco vasculares supraaórticos de calibre normal, con pequeña placa de ateroma calcificadas en origen. No se identifican adenopatías en mediastino. Pequeña hernia del hiato por deslizamiento. No se observa dilatación esofágica. No se identifican lesiones óseas. Cambio degenerativo dorsolumbares.
Impresión: Enfermedad pulmonar intersticial difusa, con algunas áreas de fibrosis. Patrón tipo NSIP fibrosa en contexto de enfermedad reumatológica. Ateromatosis aortocoronaria y de troncos vasculares supraaórticos. Pequeña hernia de hiato. Engrosamiento del pericardio, se sugiere descartar fisiología constrictiva.